Informe de TC de tórax
Hallazgos: Se ha instalado un tubo endotraqueal, con extremo distal a 28 mm de la carina. Tráquea permeable. Secreciones en vía aérea derecha, que producen obliteración parcial del bronquio fuente derecho y del bronquio para el segmento apical del lóbulo superior derecho y oclusión completa de los bronquios segmentarios del lóbulo inferior derecho. Ha aumentado el compromiso parenquimatoso del lóbulo inferior derecho, con mayor atelectasia y aparición de foco de condensación del segmento superior. Persisten áreas de atenuación en vidrio esmerilado de distribución peribronco-vascular en el lóbulo inferior izquierdo. Atelectasia parcial los segmentos basales del lóbulo inferior izquierdo. Superficie pleural sin alteraciones. Corazón de tamaño normal. Líquido pericárdico laminar. Grandes vasos mediastínicos de calibre y trayecto conservados. Ateromatosis cálcica aórtica. Linfonodos mediastínicos menores de 10 mm. Hernia hiatal por deslizamiento sin cambios. Engrosamiento parietal difuso del esófago superior y medio. Fracturas costale bilaterales y disminución de altura de cuerpos vertebrales lumbares sin cambios.
Impresión diagnóstica: Foco de condensación-atelectasia del lóbulo inferior derecho, con signos de ocupación bronquial derecha por secreciones. Resto del examen sin cambios significativos respecto a examen previo.